Informe de TC de tórax

Hallazgos:
Tráquea y bronquios principales permeables. Cisura lingular accesoria. No se observan focos de condensación, opacidades en vidrio esmerilado ni nódulos sospechosos. Nódulo sólido poligonal de 4 mm en el lóbulo medio (imagen 125), con características de linfonodo intrapulmonar. Superficies pleurales sin alteraciones. Corazón de tamaño normal. Pericardio fino. Grandes vasos mediastínicos de calibre y trayecto normales. No se observan linfonodos mediastínicos aumentados de tamaño. Nódulo ovalado mamario derecho de 12 x 6 mm. Esqueleto torácico sin lesiones de aspecto agresivo.

Impresión:
Sin evidencia de neumonía ni cambios residuales. Nódulo mamario derecho.